TOMOGRAFÍA COMPUTADA DE TÓRAX
HALLAZGOS: Vía aérea principal permeable. Tubo traqueal a 38 mm de la carina. Derrame pleural bilateral moderado, asociado atelectasia completa de los lóbulos inferiores y de las regiones posteriores de los lóbulos superiores. No se observa neumotórax. Grandes vasos mediastínicos permeables. El tronco de la arteria pulmonar mide 35 mm. Calcificaciones parietales aórticas y en troncos supraaórticos. Cámaras cardíacas de tamaño conservado. Extensas calcificaciones en el anillo mitral y prótesis valvular mitral. Moderado derrame pericárdico. Leve cantidad de líquido en el mediastino anterior, posiblemente en contexto postquirúrgico. No se identifica colecciones mediastínicas delimitadas. Tiroides heterogénea, aumentada de tamaño. Linfonodos mediastínicos de tamaño normal. Aumento de densidad del tejido adiposo subcutáneo toracoabdominal sugerente de edema. Catéter yugular derecho con extremo distal en vena cava superior y catéter yugular izquierdo con extremo distal en vena innominada. Sonda enteral avanzada a abdomen. Alambres de esternotomía continuos. Electrodos epicárdicos.
IMPRESIÓN DIAGNÓSTICA: Moderado derrame pleural bilateral asociado atelectasia de los lóbulos inferiores. Aumento de calibre de la arteria pulmonar sugerente de hipertensión pulmonar. Moderado derrame pericárdico. Ateromatosis aórtica y de troncos supraaórticos. Bocio.